Informe de TC de tórax

Hallazgos:
Árbol traqueo bronquial principal permeable. Pequeño traqueocele posterolateral derecho. Pulmones sin imágenes de condensación ni nódulos de aspecto sospechoso. Cisura accesoria de la ácigos como variante anatómica. Superficies pleurales y pericardio sin alteraciones. Corazón de tamaño normal. Grandes vasos mediastínicos de trayecto y calibre conservado. Linfonodos mediastínicos de tamaño normal. No se observan lesiones infiltrativas en esqueleto torácico. Catéter de quimioterapia con su extremo distal en vena cava superior.

Impresión:
Examen sin signos de diseminación torácica de primario de conocido.